TC de tórax

Hallazgos:
Opacificación subóptima de la arteria pulmonar y sus ramas, en este contexto no identifico defectos de llene categóricos en el árbol arterial pulmonar evaluable. Corazón de tamaño normal, con adecuada relación de las cámaras ventriculares. Pericardio fino, sin derrame. Tronco de la arteria pulmonar de calibre normal, mide 24 mm. Aorta torácica permeable y de calibre normal. Superficies pleurales sin alteraciones. Vía aérea principal permeable. No se observan focos de condensación ni nódulos sospechosos. No se aprecian linfonodos mediastínicos aumentados de tamaño. Esqueleto torácico sin lesiones de aspecto agresivo. Catéter epicutáneo derecho con extremo distal en vena cava superior. Tiroides aumentada tamaño.

Impresión diagnóstica:
Examen parcialmente limitado, sin evidencia de tromboembolismo pulmonar. Bocio.